INFORME DE TC DE TÓRAX
HALLAZGOS: Vía aérea principal permeable. No se observa imágenes de condensación ni nódulos pulmonares mayores de 6 mm. Fina banda atelectásica subsegmentaria basal izquierda. Superficies pleurales y pericardio sin alteraciones. No se observa derrame pleural. Corazón levemente aumentado de tamaño. Grandes vasos mediastínicos de trayecto y calibre normales. Pequeña adenopatía mediastínica pretraqueal derecha de 10 mm en su eje menor, de morfología normal e hilio graso normal. Otra pequeña adenopatía periesofágica derecha de 10 mm en su eje menor. Esqueleto torácico sin lesiones infiltrativas. Cambios degenerativos dorsales multisegmentarios. Fracturas costales antiguas del 5° al 9° arco costal izquierdo. Hernia de Morgani, sin signos de complicación. Disminución de la densidad tomografica del parenquima hepático.
IMPRESIÓN: Dos pequeñas adenopatías mediastínicas, inespecíficas. Hernia de Morgani sin evidencia de complicación. Esteatosis hepática.